TC de tórax

Descripción de hallazgos:
Arbol traqueo-bronquial principal permeable. En ambos campos pulmonares se observa bronquiectasias y bronquiolectasias de tracción y áreas de panalización, de predominio basal y periférico. Han aparecido extensas opacidades en vidrio esmerilado y algunos focos de relleno alveolar bilaterales, de distribución en parche y predominio central. No se observan nódulos pulmonares mayores a 3 mm. No se observa derrame pleural. Corazón de tamaño conservado. Leve derrame pericárdico. Grandes vasos mediastínicos de trayecto habitual. El tronco de la arteria pulmonar mide 31 mm, la aorta ascendente mide 34 mm y la aorta descendente 24 mm. Ateromatosis calcificada aórtica. Linfonodos mediastínicos menores a 10 mm. Esqueleto torácico sin lesiones destructivas. Cambios postquirúrgicos de by pass gástrico.

Impresión diagnóstica:
Enfermedad pulmonar difusa con fibrosis, con patrón consistente con UIP. Opacidades en vidrio esmerilado bilaterales de reciente aparición, que como primera posibilidad sugieren hemorragia alveolar en evolución. Menos probablemente pueden corresponder a cuadro inflamatorio-infeccioso. Aumento de diámetro de la arteria pulmonar. Leve derrame pericárdico. Ateromatosis calcificada aórtica.